Hallazgos: Vía aérea central permeable. No se observan focos de condensación ni nódulos sospechosos. Superficies pleurales sin alteraciones. Corazón de tamaño normal. No se observa derrame pericárdico. Grandes vasos mediastínicos de trayecto calibre normales. No se observa adenopatías mediastínicas, hiliares ni axilares. Tiroides levemente aumentada de tamaño y heterogénea. No se observa lesiones óseas destructivas.
Impresión: Examen sin evidencia diseminación torácica de primario conocido. Leve aumento de tamaño tiroideo.